TC de tórax

Hallazgos:
Árbol tráqueo-bronquial principal permeable, deformidad del lumen traqueal subglotico, y disminución del diámetro trasverso a 10 mm. La aorta presenta calcificaciones parietales; en su segmento ascendente mide 32 mm y en el descendente 29 mm. El tronco de la arteria pulmonar presenta diámetro normal de 23 mm. Corazón de tamaño normal, con calcificaciones coronarias. Pericardio sin alteraciones. Patrón reticular basal posterior bilateral de aspecto inespecífico, que puede se originado por hipoventilación. Quistes pulmonares de contenido aéreo, de 19 mm en el lóbulo superior derecho, otro de 13 mm en segmento lateral del lóbulo medio, y de 7 mm en segmento basal medial del lóbulo inferior derecho. No se observa derrame pleural. No se observa linfonodos mediastínicos. Linfonodo hiliar izquierdo de 7 mm.

Impresión:
Leve estenosis traqueal subglotica. Quistes pulmonares de contenido aéreo de aspecto enfisematoso. Ateromatosis cálcica aórtica y coronaria.